TC DE TÓRAX

HALLAZGOS:
Árbol tráqueo-bronquial principal permeable. Grandes vasos mediastínicos de trayecto y calibre normal. Opacidades lineales apicales, de aspecto residual. Pulmones bien insuflados, sin evidencias de condensación. Se observan nódulos en los siguientes segmentos: Basal posterior del LII: 2 mm, sin cambios. Apicoposterior del LSI: 3 mm, sin cambios. Además se visualizaron nódulos pequeños en los segmentos apical del LSD: 3 mm, sin cambios y superior del LII: 3 mm, también sin cambios No se observa derrame pleural. Linfonodos mediastínicos menores a 11 mm. Corazón de tamaño normal.

IMPRESIÓN:
Nódulos pulmonares de naturaleza indeterminada, sin cambios al comparar con exámenes previos.